TC de tórax
Descripción de hallazgos: Examen técnicamente adecuado, con buena opacificación de la arteria pulmonar y sus ramas. Defectos de llene de predominio central en las ramas de la arteria pulmonar en la porción distal de la arteria segmentaria derecha, segmentarias para el lóbulo superior derecho, segmentarias del lóbulo medio y segmentarias de la língula Tronco de la arteria pulmonar de mide 31 mm de diámetro. Cámaras cardiacas de tamaño conservado, con relación VD/VI < 1. Vasos mediastínicos sin variaciones en su recorrido. Elongación de la aórta. No se observan linfonodos mediastínicos aumentados de tamaño. En mediastino inferior se observa gran hernia hiatal, con estómago ascendido completamente hacia el mediastino. Superficies pleurales y pericardio sin alteraciones. Árbol traqueo-bronquial principal permeable. Pulmones adecuadamente insuflados, con atelectasias pasivas bsales posteriores y banda atelectásica lingular izquierda. No se observan imágenes de condensación ni nódulos. Columna dorsal con múltiples cambios degenerativos.
Impresión: Tromboembolimo pulmonar agudo . Atelectasias subsegmentarias. Gran hernia hiatal con estómago ascendido hacia el torax.